Descripción de hallazgos: Árbol traqueo-bronquial principal permeable. Persiste atelectasia parcial del lóbulo medio y basal derecha, sin cambios. Atelectasia subsegmentaria basal izquierda. Se observa estabilidad en el tamaño de los nódulos pulmonares ubicados en el lóbulo superior derecho el cual mide 2 mm (imagen 113), el segmento anterior del LSI (imagen 100) y en relación a la cisura izquierda, mide 3 mm (imagen 198). Superficies pleurales y pericardio sin alteraciones. Corazón de tamaño normal. Grandes vasos mediastínicos de trayecto normal. Persiste drenaje venoso de la extremidad superior y hemitorax derecho a través de colaterales hasta la vena ácigos, la cual drena normalmente en la vena cava superior. No se observa medio de contrate en vena subclavia derecha, Stent del tronco venoso izquierdo sin cambios respecto a estudio previo. No se observan adenopatías mediastínicas. Esqueleto torácico sin evidencias de lesiones traumáticas e infiltrativas.
Impresión diagnóstica: Control de cáncer de colon, con nódulos pulmonares sin cambios significativos. Oclusión crónica del eje venoso subclavio - tronco derecho, con flujo colateral.